Informe de TC de tórax
Descripción de hallazgos: Tráquea y bronquios principales permeables. Secreciones traqueales. Pequeños focos relleno alveolar asociados a vidrio esmerilado en segmentos posterior del lóbulo superior derecho, lateral del lóbulo medio y algunos escasos en segmento basal posterior del lóbulo inferior derecho. Ascenso del hemidiafragma derecho. Nódulo de 6 mm en segmento superior del lóbulo inferior derecho de ubicación subpleural, presente en estudio previo disponible del 2007 y de similar tamaño. Atelectasia subsegmentaria basal posterior del lóbulo inferior derecho. No se observa derrame pericárdico ni pleural. Cambios postquirúrgicos de cirugía de revascularización miocárdica, clips quirúrgicos de revascularización y cerclajes esternales continuos. Extensas calcificaciones en arterias coronarias. LIMA a DA y Puente Ao aparentemente hacia CX. Corazón impresiona de tamaño conservado. Grandes vasos mediastínicos de calibre conservado. Extensas calcificaciones en aorta, mayores en arco y en vasos supraaórticos. No se identifican adenopatías mediastínicas ni axilares. Cambios degenerativos de la columna dorsal y discreto hundimiento de la plataforma superior de algunos cuerpos vertebrales dorsales. Osteopenia difusa. Pequeña lesión con densidad grasa en relación al plano muscular de la pared torácica derecha, bajo la escápula. Electrodos epicárdicos. Granulomas esplénicos.
Impresión: Pequeños focos de condensación en lóbulo superior derecho y lóbulo medio, y escasos en lóbulo inferior derecho de aspecto inflamatorio infeccioso. Ascenso del hemidiafragma derecho. Ateromatosis aortocoronaria y vasos supraaórticos. Cambios postquirúrgicos de cirugía de revascularización miocárdica. Pequeña lesión de estirpe lipomatosa de la pared torácica derecha.